TOMOGRAFÍA COMPUTADA DE TÓRAX

HALLAZGOS:
Arbol traqueo-bronquial principal permeable. Bandas apicales bilaterales de aspecto residual. Bronquiectasias del segmento apical del lóbulo superior derecho, sin cambios. Nódulo en el segmento apical del lóbulo superior derecho de 11 mm de diámetro, con áreas de densidad adiposa que corresponden a hamartoma, sin cambios. Múltiples nódulos pulmonares sólidos, bilaterales, que miden entre 3 y 9 mm, de aspecto indeterminado, que no han aumentado en número ni en tamaño. Tenue opacidad en vidrio esmerilado en relación a nódulos del segmento apical posterior izquierdo, de carácter inespecífico. No se observan focos de condensación. Quiste enfisematoso aislada de hasta 6 mm de carácter inespecífico, sin cambios. No se observa derrame pleural ni pericárdico. Vasos mediastínicos de calibre normal, permeables. Adenopatías mediastínicas sin cambios, de hasta 11-12 mm de diámetro. Escasas placas ateromatosas cálcicas aórticas. Catéter venoso subclavio izquierdo con extremo distal en el tronco braquiocefálico izquierdo.

IMPRESIÓN:
Múltiples nódulos pulmonares de carácter indeterminado, sin variaciones al comparar con el examen anterior. Adenopatías mediastínicas.